TC de tórax
Hallazgos: Artefacto de movimiento, lo cual disminuye la sensibilidad del examen. Se obtiene adecuada representación del tronco de la arteria pulmonar que presenta un diámetro de 22 mm, al igual que sus ramas principales y segmentarias. No se observa defectos de llene que sugieran tromboembolismo pulmonar. Pulmones adecuadamente insuflados. Imágenes aisladas de enfisema paraseptal en el lobulo superior derecho y lóbulo inferior izquierdo. No se identifican linfonodos mediastínicos. Silueta cardíaca dentro de límites normales. Árbol traqueo bronquial principal permeable.
Impresión: Examen sin evidencias de tromboembolismo pulmonar.